Tomografía computada de tórax
Descripción de hallazgos: Tráquea y bronquios principales permeables, de calibre normal. Pulmones adecuadamente insuflados. Pequeños focos de condensación con halo en vidrio esmerilado en segmentos apical y posterior del lóbulo superior derecho y en segmentos superior, basales lateral y posterior de lóbulo inferior derecho, y en segmento superior del lóbulo inferior. Atelectasia de segmentos basales de ambos lóbulos inferiores. Moderado derrame pleural bilateral, mayor izquierda, con densidad líquida. No se identifica neumotórax. No se observa linfonodos mediastínicos mayores de 10 mm. Mínima neumomediastino. Corazón de tamaño normal. Sin derrame pericárdico. Dilatación aneurismática de la aorta ascendente, mide 40 mm. Tronco de la arteria pulmonar de 25 mm. Esófago dilatado con contenido hidroaéreo. Anastomosis esofagoyeyunal permeable, sin evidencia de filtración. Ascenso de asas de yeyuno. Sonda enteral con extremo distal infradiafragmático. Catéter venoso central yugular derecho con extremo distal en aurícula derecha. Esqueleto torácico sin lesiones infiltrativas ni traumáticas evidentes. Enfisema las partes blandas del tórax, de mayor cuantía en regiones supraclaviculares.
Impresión: Foco de condensación con halo en vidrio esmerilado en lóbulo superior e inferior derecho del lóbulo inferior izquierdo de probable origen inflamatorio infeccioso. Moderado derrame pleural bilateral, mayor izquierda. Dilatación aneurismática de aorta ascendente. Mínimo neumomediastino y moderado enfisema de partes blandas del tórax. Hernia hiatal.